Tomografía computada de tórax
Hallazgos: Aorta de calibre y trayecto normales. No se observa flap de disección ni hematoma intramural. Placas ateromatosas parcialmente calcificadas parietales. Orígenes de troncos supraaórticos, arterias coronarias, tronco celíaco, arteria mesentérica superior y arterias renales permeables. Válvula aórtica tricúspide. Las medidas de la aorta son: Segmento Medida (mm) Plano valvular aórtico 20 x 29 Porción sinusal 30 x 32 x 33 Unión sino-tubular 28 x 30 Aorta ascendente 32 x 33 Arco transverso 23 x 23 Aorta descendente 17 x 19 Cambios post quirúrgicos de revascularización miocárdica, con presencia de clips y electrodos epicárdicos. Cardiomegalia global, con relación VD/VI conservada. Calcificaciones coronarias. Puentes aortocoronarios desde la cara anterolateral derecha de la aorta ascendente a ACD, de la cara anterior de la aorta a rama OM y de arteria mamaria interna izquierda a DA, permeables. Adelgazamiento e infiltración adiposa subendocárdica de la pared anteroseptoapical y lateral del VI; otro foco de adelgazamiento miocárdico en la pared inferior en los tres tercios del VI. Tronco de la arteria pulmonar de 31 mm de diámetro. No se identifican defectos de llene en el árbol arterial pulmonar compatibles con trombos. No se observa linfonodos mediastínicos aumentados de tamaño. Superficies pleurales y pericardio sin alteraciones. Árbol traqueo-bronquial principal permeable. No se observa focos de condensación ni nódulos sospechosos. Pequeño quiste aéreo de pared fina de 10 mm en el segmento superior del lóbulo inferior izquierdo. Engrosamiento septal liso y del intersticio axial bilateral. Esqueleto torácico sin lesiones traumáticas recientes ni destructivas. Alambres de esternotomía alineados y continuos. Hígado de contornos nodulares, con mayor amplitud de las cisuras y prominencia de los segmentos izquierdos. Lesión focal hepática en el segmento VIII que mide aproximadamente 58 mm y presenta realce con el medio de contraste en fase arterial. Bazo de tamaño normal, no se observa líquido libre peritoneal. Dilatación de estructuras venosas adyacentes al esófago distal.
Impresión diagnóstica: Ateromatosis coronaria, con cambios postquirúrgicos de revascularización miocárdica, con puentes aortocoronarios permeables. Infarto antiguo anteroapical, lateral e inferior del VI. Cardiomegalia global. Signos de edema pulmonar. Leve dilatación del tronco de la arteria pulmonar. Signos de daño hepático crónico y lesión focal hepática, que se sugiere estudiar con RM de hígado. Várices periesofágicas.